Descripción de hallazgos:
Árbol traqueo-bronquial principal permeable. No se observa focos de condensación. Nódulos sólidos pulmonares bilaterales de distribución aleatoria y de predominio basal, de distintos tamaños, el mayor en el segmento basal lateral del lóbulo inferior derecho, de 17 mm de diámetro. Leve enfisema pulmonar paraseptal. Derrame pleural laminar bilateral, mayor a derecha. No se observa neumotórax. Superficie pericárdica sin alteraciones. Corazón de tamaño normal. Grandes vasos mediastínicos de calibre y trayecto normales. Calcificaciones parietales aórticas. Adenopatías hiliares e intrapulmonares a derecha, mediastínicas paratraqueales inferiores izquierdas, subaórticas, retrocrurales derechas y paraesofágicas de hasta 17 mm, algunas con centro hipodenso sugerente de necrosis. Engrosamiento parietal masiforme excéntrico que compromete los tercios medio e inferior del esófago hasta la unión esofagogástrica, de hasta 4 cm de espesor y aproximadamente 10 cm de longitud, determinando una estenosis segmentaria con dilatación esofágica proximal. Esta lesión contacta la vena cava inferior, el seno coronario, la pared posterior de la aurícula izquierda y la cara anterior de la aorta descendente. Esqueleto torácico sin lesiones traumáticas ni infiltrativas evidentes. Nódulos tiroideos bilaterales hipodensos, de hasta 6 mm en el lóbulo izquierdo.

Impresión:
Engrosamiento parietal masiforme esofágico de aspecto neoplásico, asociado a adenopatías hiliares derechas y mediastínicas y nódulos sólidos pulmonares bilaterales, compatibles con implantes secundarios. Derrame pleural laminar. Leve enfisema pulmonar. Nódulos tiroideos bilaterales.